INFORME DE TC DE TÓRAX

HALLAZGOS:
Árbol tráqueo-bronquial principal permeable. Pulmones sin imágenes de condensación. Se observa nódulo sólido poligonal, de 6 mm en segmento lateral de lóbulo medio derecho (imagen 172). Nódulo sólido de borde regular, de 8 mm en segmento basal lateral de lóbulo inferior derecho (imagen 216). Bandas parenquimatosas de aspecto residual en el LID, asociado a placas de engrosamiento pleural. No se observa derrame pleural. Pericardio sin alteraciones. Corazón de tamaño normal. Grandes vasos mediastínicos de trayecto conservado. Arteria pulmonar de 34 mm. Ateromatosis en arco aórtico y tronco braquiocefálico derecho. Adenopatía de 10 mm paratraqueal superior izquierda (2L). Espondilosis en columna torácica.

IMPRESIÓN DIAGNÓSTICA:
Linfonodo intrapulmonar en lobulo medio. Nódulo de naturaleza indeterminada en el LII Adenopatía mediastínica superior. Dilatación del tronco de la arteria pulmonar.